TOMOGRAFÍA COMPUTADA DE TÓRAX

HALLAZGOS:
Arbol traqueobronquial permeable, de trayecto conservado. Opacidades en vidrio esmerilado peribronquial asociado a leve dilatación y engrosamiento bronquial en el lóbulo superior derecho. En los segmentos basales del lóbulo inferior izquierdo se observan bronquiectasias, disminución de volumen y bandas lineales de aspecto fibroso. Se asocian a aumento de densidad en vidrio esmerilado y un foco de condensación de base pleural con centro hipodenso y realce en las paredes en el segmento basal posterior. Nódulo pulmonar sólido de 3 mm y contornos espiculados en lóbulo superior derecho. No se observa derrame pleural. Grandes vasos mediastínicos de trayecto y calibre normales. La aorta descendente mide 35 mm de diámetro, y la descendente 26 mm. Dilatación de arterias bronquiales. El tronco de la arteria pulmonar mide 21 mm. Corazón de tamaño normal. Pericardio sin alteraciones. Múltiples linfonodos mediastínicos con diámetro menor a 7 mm. Adenopatías hiliares bilaterales. Cambios quirúrgicos de gastrectomía.

IMPRESIÓN DIAGNÓSTICA:
Signos de aspecto inflamatorio en el lóbulo superior derecho y foco de condensación en el lóbulo inferior izquierdo que plantea el diagnóstico de una enfermedad infecciosa. El diagnóstico diferencial es una neoplasia pulmonar. Se sugiere control evolutivo. Dilatación de arterias bronquiales en relación a dilatación bronquial bilateral.